Tomografía computada de tórax

Descripción de hallazgos:
Árbol traqueo-bronquial principal permeable. Pulmones sin imágenes de condensación ni nódulos. Persiste banda atelectásica basal izquierda. Corazón de tamaño normal. Superficies pleurales y pericardio sin alteraciones. Grandes vasos mediastínicos de trayecto y calibre normales. Reservorio de quimioterapia en pared torácica superior izquierda, con catéter subclavio izquierdo bien posicionado. Dilatación con nivel hidroaéreo y con retención de contenido a nivel del esófago cervical y porción proximal del esófago torácico, con zona de cambio de calibre y leve engrosamiento parietal a nivel de la anastomosis esófago-gástrica, sin cambios significativos respecto a examen previo. Se observan adenopatías mediastínicas a nivel subaórtico de 17mm (en estudio previo medía 20mm), subcarinal de 13 mm (en estudio previo medía 23 mm), paratraqueal inferior izquierda de 8mm (en estudio previo medía 11 mm). Adenopatía supraclavicular izquierda de 12 mm (en estudio previo de 13mm). Remanente tímico aumentado de tamaño, similar a examen previo. Glándula tiroides de aspecto nodular, con calcificación en el lóbulo derecho, sin cambios en relación a examen previo. Esqueleto torácico sin alteraciones significativas.

Impresión diagnóstica:
Control de cáncer gástrico con alteraciones compatibles con estenosis de la unión gastroesofágica, sin cambios significativos respecto a examen previo. Disminución de tamaño de adenopatías mediastínicas y supracalvicular con respecto a estudio anterior. Bocio nodular e hiperplasia tímica estables respecto a control previo.